Tomografía computada de tórax

Hallazgos:
Árbol traqueo-bronquial principal permeable. Leve engrosamiento bronquial difuso. Pulmones hipoinsuflados. Opacidades en vidrio esmerilado y condensaciones, parcheadas difusas panlobares, peribroncovasculares y periféricas. No se observan nódulos pulmonares mayores de 5 mm de diámetro. Derrame pleural laminar derecho. Pericardio sin alteraciones. Corazón de tamaño normal. Ateromatosis aortocoronaria parcialmente calcificada. Los grandes vasos mediastínicos de calibre conservado. El tronco de la arteria pulmonar mide de 27 mm de diámetro. Adenopatía paratraqueal inferior derecho aumentado tamaño de hasta 10 mm de diámetro, con múltiples otros linfonodos mediastínicos prominentes. Esqueleto torácico sin lesiones traumáticas ni destructivas. Catéter venoso central periférico, con extremo distal en aurícula derecha.

Impresión diagnóstica:
Extensa neumonía multifocal, con hallazgos sugerentes de COVID-19. Ateromatosis aórtico y coronaria. Adenopatía paratraqueal inferior derecha.